TC DE TÓRAX
DESCRIPCIÓN DE HALLAZGOS: Árbol tráqueo bronquial principal permeable. Escasas secreciones traqueales. Opacidad nodular de morfología poligonal y adosado a la cisura en lóbulo superior derecho de 6 mm, con características de un linfonodo intrapulmonar. No observo focos de condensación ni nódulos pulmonares de aspecto sospechoso. Superficies pleurales y pericardio sin alteraciones. Corazón de tamaño normal. Grandes vasos mediastínicos de trayecto y calibre normal. Tronco de la arteria pulmonar mide 22 mm. No observo linfonodos mediastínicos mayores a 10 mm. Esqueleto torácico sin lesiones traumáticas ni destructivas evidentes. Tornillo de tenodesis en cabeza humeral derecha.
IMPRESIÓN DIAGNÓSTICA: Examen sin hallazgos patológicos significativos.